Informe de TC de tórax

Descripción de hallazgos:
Vía aérea principal permeable. No se observa focos de condensación ni nódulos pulmonares mayores de 3 mm. No se observa derrame pleural. Grandes vasos del mediastino de trayecto y calibre conservados. Corazón de tamaño normal. Reservorio de quimioterapia en pared torácica anterior izquierda, con catéter con extremo insinuado en vena cava superior. No se observa linfonodos mediastínicos mayores de 10 mm. Linfonodo hiliar derecho de 7 mm, inespecífico. Esqueleto torácico sin lesiones destructivas.

Impresión:
Adenopatía hiliar derecha, inespecífica. Resto del examen sin hallazgos significativos.